HALLAZGOS: Tras la administración del medio de contraste yodado, se obtuvo adecuada opacificación del tronco y las ramas de la arteria pulmonar hasta el nivel subsegmentario. La arteria pulmonar mide hasta 2,7 cm a nivel del tronco. No se observan defectos de llenado luminales sugerentes de trombo. Cámaras cardiacas de tamaño conservado, con relación ventrículo derecho/ventrículo izquierdo menor a 1. No se observa derrame pericárdico Aorta torácica y grandes vasos de calibre conservado, sin alteraciones. Campos pulmonares hipoinsuflados con atelectasias subsegmentarias derechas y de los segmentos anterior del lóbulo superior y basales del lóbulo inferior izquierdo. Elementos de sutura que impresionan estar en relación a la língula. Derrame pleural bilateral de leve cuantía, de predominio izquierdo. Cambios posquirúrgicos de la pared torácica anterior, con suturas metálicas indemnes, aumento de la atenuación del tejido adiposo mediastínico y algunas burbujas, sin colecciones. Ascenso del hemidiafragma izquierdo, hasta el nivel del arco aórtico, con ángulo esplénico del colon, estómago, bazo y riñón izquierdo en situación paracardiaca.
IMPRESIÓN DIAGNÓSTICA: Examen negativo para TEP. Cambios posquirúrgicos de esternotomía y segmentectomía lingular recientes, según lo descrito. Derrame pleural bilateral leve.